Hallazgos: Grandes vasos mediastínicos de trayecto y calibre normal. En el segmento superior del lóbulo inferior izquierdo se observa una masa bilobulada de aproximadamente 53 x 37 mm, que contacta la pared torácica posterior en 42 mm. Se asocia a una masa de adenopatías confluentes en el hilio, la que engloba la rama izquierda de la arteria pulmonar, provocando marcada disminución de su calibre. Hay algunos nódulos sólidos satélites a esta lesión de hasta 7mm. Dos nódulos de 4 mm en el segmento superior del lóbulo inferior derecho. No se observa derrame pleural. Adenopatía paratraqueal inferior izquierda de 17 mm en su eje menor Corazón de tamaño normal. Pequeñas hernias de Bochdalek bilaterales, conteniendo tejido adiposo.
Impresión diagnóstica: Masa pulmonar izquierda. Nódulos pulmonares derechos de naturaleza indeterminada. Adenopatías hiliares izquierdas y adenopatía mediastínica.